Informe de TC de tórax

Hallazgos:
La adenopatía supraclavicular derecha que medía 10 mm. actualmente mide 17 mm. La adenopatía mediastínica que medía 16 mm. en el diámetro menor actualmente mide 2,4 cm. en este mismo diámetro. El resto de los linfonodos mediastínicos visibles no presentan variaciones. Persisten engrosamientos de partes blandas en relación al bronquio fuente derecho sin variaciones significativas. Persisten también los cambios actínicos y la lesión aplanada del lóbulo superior derecho, también sin variaciones. No se han agregado nódulos pulmonares. No se observa derrame pleural. Estructura ósea de aspecto normal.